Hallazgos: Vía aérea principal permeable. Algunas bronquiectasias cilíndricas bilaterales. Opacidades pleuroparenquimatosas apicales bilaterales retráctiles, con algunas calcificaciones, de aspecto secuelar. No se observa focos de condensación. Opacidades reticulares y en vidrio esmerilado de distribución parcheada, tanto periféricas como peribroncovasculares, asociadas a bronquiolectasias por tracción, sin panalización. En los lóbulos superiores se observa un tenue vidrio esmerilado periférico, especialmente a derecha. No se observa nódulos pulmonares sospechosos ni derrame pleural. Pequeño nódulo a 4 mm en el segmento anterior del lóbulo superior derecho (imagen 112). Grandes vasos mediastínicos de calibre conservado, con extensas calcificaciones parietales aórticas y en troncos supraaórticos. Corazón de tamaño normal, calcificaciones coronarias, no se observa derrame pericárdico. No se identifica adenopatías mediastínicas o hiliares, algunos linfonodos mediastínicos calcificados. Esqueleto torácico sin lesiones traumáticas o infiltrativas. Nódulos hipodensos renales bilaterales, el mayor a derecha de 38 mm, de aspecto quístico.
Impresión: Tenue vidrio esmerilado de lóbulos superiores, que impresiona de residual de proceso agudo en resolución. Bronquiectasias bilaterales y enfermedad pulmonar difusa con elementos de fibrosis, con patrón inconsistente con UIP, posiblemente en contexto de enfermedad de base. Ateromatosis aortocoronaria.